Hallazgos: Árbol traqueo-bronquial principal permeable. Imagen quística aérea pequeña aislada en el segmento apical del LSD. Pulmones sin imágenes de condensación ni nódulos mayores de 5 mm. Superficies pleurales y pericardio sin alteraciones. Corazón de tamaño normal. Grandes vasos mediastínicos de trayecto y calibre normales. Arteria pulmonar mide 27 mm. No se observa linfonodos mediastínicos aumentados de tamaño. Esqueleto torácico sin lesiones.
Impresión: Examen sin hallazgos significativos.